TC de tórax
Descripción de hallazgos: Vía aérea principal permeable. Se han resuelto las opacidades en vidrio esmerilado del segmento superior del LID y la condensación del segmento basal posterior. Nueva condensación periférica retráctil en el LID. Superficies pleurales y pericardio sin alteraciones. Corazón de tamaño normal, con adecuada relación ventricular. Ateromatosis aortocoronaria. Defecto de llene de la rama de la arteria pulmonar para el segmento basal posterior del LID, sugerente de trombo. Grande vasos mediastínicos de calibre normal. El tronco de la arteria pulmonar mide 24 mm. No se observa adenopatías mediastínicas. Se han hecho más evidentes las lesiones oseas que comprometen vértebras dorsales, esternón y costillas.
Impresión diagnóstica: Tromboembolismo pulmonar, sin signos de sobrecarga ventricular derecha. Foco de condensación basal derecho, posiblemente infarto pulmonar. Ateromatosis aortocoronaria. Mayor representación de las lesiones secundarias óseas.